Tomografía computada de tórax

Hallazgos:
Examen técnicamente adecuado, con buena opacificación de la arteria pulmonar y sus ramas. No se observan defectos de llene en el árbol arterial pulmonar compatibles con trombos. Como variante anatómica se observa rama de arteria pulmonar accesoria para el lóbulo medio. Tronco de la arteria pulmonar de 26 mm de diámetro. Cámaras cardiacas de tamaño conservado, con relación VD/VI < 1. Grandes vasos mediastínicos de calibre conservado. ateromatosis aórtica, de los troncos supraaórticos y coronaria. Catéter venoso central izquierdo y derecho con extremo distal en vena cava superior. No se observan linfonodos mediastínicos aumentados de tamaño. Superficies pleurales y pericardio sin alteraciones. Vía aérea principal permeable. Engrosamiento bronquial difuso. Pulmones adecuadamente insuflados, sin imágenes de condensación. Nódulo sólido de 5 mm, de contornos irregulares (imágenes 89) del segmento anterior del lóbulo superior izquierdo. Atelectasias en ambas bases pulmonares. Esqueleto torácico sin lesiones destructivas.

Impresión diagnóstica:
Sin evidencia de tromboembolismo pulmonar. Nódulo sólido izquierdo, indeterminado. Ateromatosis aórtica y coronaria.